Descripción de hallazgos:
Árbol tráqueo-bronquial principal permeable. Engrosamiento bilateral de las paredes bronquiales y fenómenos de impactación mucosa, especialmente en los lóbulos inferiores. Algunas bronquiectasias cilíndricas en lóbulos superiores y lóbulo medio. Pequeño foco de condensación y opacidad en vidrio esmerilado periféricos en el lóbulo medio. Pequeños nódulos centrolobulillares con distribución en “árbol en brote” en lóbulo superior derecho y, en menor medida, en el lóbulo medio y lóbulo superior izquierdo. Atelectasia subsegmentaria basal derecha. Imagen quística de 4 mm en lóbulo inferior derecho. Nódulos de 3 mm en segmento anterior del lóbulo superior derecho y en segmento basal lateral del lóbulo inferior izquierdo. No se observa derrame pleural ni pericardico. Grandes vasos mediastínicos de trayecto y calibre normales, con finas calcificaciones parietales aórticas y en origen de arteria subclavia izquierda. Corazón de tamaño normal. No se observa linfonodos mediastínicos aumentados de tamaño. Pequeña hernia hiatal por deslizamiento y hernia diafragmática posterior derecha.

Impresión diagnóstica:
Signos inflamatorios de la vía aérea, pequeñas bronquiectasias bilaterales y hallazgos compatibles con bronquiolitis infecciosa. Pequeños nódulos pulmonares de naturaleza indeterminada. Ateromatosis aórtica y de troncos supraaórticos.